Informe de TC de tórax
Hallazgos: Adecuado contraste de la arteria pulmonar y sus ramas, no se observaron defectos de llenado que sugieran trombos. El tronco de la arteria pulmonar mide 29 mm. Corazón de tamaño conservado, aumento de grosor de la pared del VI. Calcificación del anillo mitral, de músculos papilares izquierdos y arterias coronarias. No se observa derrame pericárdico. Aorta torácica permeable de calibre normal, con calcificaciones parietales, así como en los troncos supraaórticos. Linfonodos cervical inferior izquierdo y mediastínicos de hasta 12 mm en los grupos paratraqueal superior e inferior derechos, subaórtico y subcarinal. Nódulos parcialmente calcificados infratiroideos de hasta 13 mm, pudieran corresponder a paratiroides hipertróficas. Hernia hiatal por deslizamiento. No se observa derrame pleural. Vía aérea principal permeable. Ha aumentado la extensión del compromiso pulmonar bilateral, actualmente corresponde a vidrio esmerilado prácticamente panlobar, con algunos pequeños focos de condensación periféricos en los lóbulos inferiores. Alteración difusa de la densidad ósea, con algunas lesiones de partes blandas y disminución de altura cuerpos vertebrales, concordante con el antecedente de nefropatía crónica. Cálculos calcificados en el lumen de la vesícula biliar. Atrofia renal bilateral.
Impresión: Sin evidencias de tromboembolismo pulmonar. Aumento del compromiso pulmonar bilateral. Hipertrofia ventricular izquierda. Adenopatías mediastínicas. Hernia hiatal. Colelitiasis.